TOMOGRAFÍA COMPUTADA DE TÓRAX
DESCRIPCIÓN DE HALLAZGOS: Árbol traqueo-bronquial principal permeable. Cambios posquirurgicos con elementos de sutura en el LSI, lingula y LII. Nódulos sólidos de 9 mm en el segmento apico-posterior del LSI (imagen 72) y de 3 mm en el segmento posterior de LSD (imagen 92), no visibles en estudio previo. No se observa focos de condensación. Atelectasias subsegmentarias en segmentos basales posteriores. Pleura y pericardio sin alteraciones. Corazón de tamaño normal. Grandes vasos mediastínicos de trayecto y calibre normales. No se identifican linfonodos mediastinicos mayores de 10 mm. Esqueleto torácico sin lesiones de aspecto agresivo. Reservorio de quimioterapia en hombro izquierdo con catéter con extremo distal en vena cava superior.
IMPRESIÓN: Nodulos pulmonares compatibles con implantes secundarios. Cambios postquirurgicos pulmonares.